Informe de TC de tórax
Hallazgos: Bronquiectasias cilíndricas en lóbulo superior derecho, lóbulo medio, língula y bronquio para el segmento anterior del LID, con presencia de tapones mucosos en sus segmentos distales, nódulos centrolobulillares algunos con morfología de árbol en brote y pequeños focos de relleno alveolar hacia distal, sin cambios significativos. Ha aparecido un tapón mucoso en el bronquio para el segmento posterior del LII, también con discretas opacidades peribronquiolares. Resolución completa de la opacidad nodular del lóbulo inferior izquierdo. Atelectasia cicatricial del lóbulo medio y atelectasia subsegmentaria del LII sin cambios. No se identifica nódulos pulmonares sospechosos. Ha aparecido un engrosamiento pleural focal de 12 mm en el segmento superior del LII. Sin derrame pleural ni pericárdico. Cardiomegalia global sin cambios. Grandes vasos mediastínicos de calibre y trayecto normal. Ateromatosis aórtica. No se observa linfonodos mediastínicos aumentados de tamaño. No se observa lesiones óseas destructivas. Glándula tiroides heterogénea. Hernias diafragmáticas posteriores con contenido adiposo. Lesión focal hepática hipodensa en el segmento III de 8 mm, inespecífica.
Impresión diagnóstica: Resolución del nódulo del lóbulo inferior izquierdo. Bronquiectasias, pequeños focos de relleno alveolar y signos inflamatorios de la vía aérea bilaterales. Cardiomegalia y ateromatosis aórtica sin cambios.